Informe de TC de tórax

Hallazgos:
Pulmones hipoinsuflados. Finas bandas atelectásicas en la base pulmonar derecha. Nódulo de 4 mm de diámetro yuxta diafragmático en el segmento basal ántero-medial del lóbulo inferior izquierdo. Arbol traqueobronquial principal permeable. Estructuras vasculares mediastínicas sin alteraciones salvo abundantes placas calcificadas en las paredes aórticas. No se observan linfonodos mediastínicos aumentados de tamaño. Cámaras cardiacas de tamaño normal.

Impresión:
Ateromatosis cálcica aórtica. Pequeño nódulo de naturaleza indeterminada en el lóbulo inferior izquierdo.